TC de tórax

Hallazgos:
Árbol tráqueo bronquial principal permeable. Bronquiectasias en el segmento anterior del lóbulo superior izquierdo y segmento superior del LII, asociadas a lesiones cicatriciales. Tambien se observa algunas bronquiectasias por tracción en relación a fenómenos de fibrosis periosteofitos en el lóbulo inferior derecho. Numerosos nódulos pulmonares bilaterales, más numerosos a derecha, algunos de ellos poligonales (con aspecto de linfonodos intrapulmonares), sin cambios con respecto a tomografia computada previa del 2008. Tenues nódulos centrolobulillares del segmento basal anterior del lóbulo inferior izquierdo. No se observa derrame pleural. Corazón de tamaño normal. Linfonodos mediastínicos de hasta 10 mm, algunos calcificados. Tronco de la arteria pulmonar de diámetro en límite máximo. Restantes vasos mediastínicos de calibre normal. Ateromatosis aórtica cálcica. Esqueleto torácico sin alteraciones significativas. Lesión de aspecto quística renal derecha, parcialmente calcificada, de 35 mm. Hernias de Bochdaleck bilaterales, con contenido adiposo, sin evidencias de complicación.

Impresión:
Bronquiectasias según lo descrito. Nódulos centrolobulillares inferiores izquierdos de probable etiología inflamatorio-infecciosa. Múltiples nódulos pulmonares sólidos bilaterales, más numerosos a derecha, que cumplen con criterios de benignidad (estables en más de dos años) Ateromatosis aórtica cálcica.